Informe de TC de tórax
Descripción de hallazgos: Se obtiene contraste suficiente de la arteria pulmonar y sus ramas. No se observa defectos de llene sugerentes de trombo. El tronco de la arteria pulmonar se observa de calibre normal. No se observa focos de condensación. Bandas atelectásicas en los lóbulos inferiores. El árbol traqueobronquial se observa permeable. No se observan linfonodos mediastínicos aumentados de tamaño. No se observa derrame pleural. Hematoma de pared anterior en relación al ingreso de cateter venoso subclavio derecho. El extremo distal del cateter se encuentra en vena yugular.
Impresión: Examen negativo para tromboembolismo pulmonar.